Informe de TC de tórax
Hallazgos: Árbol traqueo-bronquial principal permeable. Ascenso gástrico opacificado parcialmente con contraste oral, observándose filtración del medio de contraste hacia mediastino posterior y espacio visceral cervical izquierdo en relación a defecto del aspecto lateral derecho del plano de la anastomosis cervical.Hacia distal, no se evidencia filtración en la sutura gástrica. Colecciones hidroaéreas en mediastino posterior sin variaciones significativas respecto a estudio previo. Se ha instalado un tubo de drenaje pleural percutáneo, con extremo distal en cavidad pleural anterior derecha y disminución del componente aéreo de hidroneumotorax derecho. Mayor expansión del segmento medial del lobulo medio, manteniéndose imágenes de relleno alveolar y atelectasias del lóbulo inferior derecho y atelectasias segmentarias del lóbulo superior derecho e inferior izquierdo. Derrame pleural izquierdo sin variaciones. Corazón de tamaño normal. No hay derrame pericárdico. Grandes vasos mediastínicos sin alteraciones. Catéter venoso central yugular derecho con extremo distal insinuado en aurícula derecha. Persiste severo enfisema de las partes blandas cervicales, toráxicas y dorsales bilaterales. Moderada cantidad de líquido en partes blandas periescapulares. No se observa linfonodos mediastínicos aumentados de tamaño. Clip quirúrgico en relación a aorta descendente. Esqueleto torácico sin lesiones traumáticas ni infiltrativas evidentes.
Impresión: Moderado hidroneumomediastino.Hallazgos sugerentes de colecciones hidroaéreas en mediastino posterior, en relación a ascenso gástrico, observando imagen compatible con filtración desde el plano de la anastomosis a nivel cervical. Hidroneumotórax derecho con contenido aéreo en el componente líquido, con tubo de drenaje pleural bien situado. Severo enfisema de partes blandas, sin cambios.